Tomografía computada de tórax

Hallazgos:
Árbol traqueo-bronquial principal permeable. Leve engrosamiento parietal bronquial. Disminución de volumen pulmonar. Han aumentado las opacidades con atenuación en vidrio esmerilado principalmente en ambos lóbulos superiores, manteniendo su distribución parcheada bilateral y con predominio peribroncovascular. Las bronquiectasias y bronquiolectasias por tracción no han variado significativamente. No se identifica imágenes de condensación ni aparición de nódulos sospechosos. Enfisema paraseptal leve, sin cambios. No se observa derrame pleural. El tronco de la arteria pulmonar se encuentra aumentado de calibre, mide 30 mm de diámetro. El resto de grandes vasos mediastínicos de calibre conservado. Corazón de tamaño normal. No se observa derrame pericárdico. No se identifica linfonodos mediastínicos aumentados de tamaño. Esqueleto torácico sin lesiones traumáticas o infiltrativas evidentes. Clips mediastínicos y material de sutura en el lóbulo medio. En segmentos visibles del abdomen, se identifica disminución difusa de la densidad hepática.

Impresión:
Enfermedad pulmonar fibrosante inconsistente para UIP, con aumento del componente en vidrio esmerilado principalmente en ambos lóbulos superiores que puede corresponder a una exacerbación o infección. Leve enfisema pulmonar. Aumento de calibre del tronco de la arteria pulmonar, hallazgo sugerente de hipertensión pulmonar. Esteatosis hepática.